INFORME DE TC DE TÓRAX
HALLAZGOS: Tráquea y bronquios permeables. Secreciones bronquiales bilaterales. Condensación en el lóbulo inferior derecho, que compromete los segmentos basales. Atelectasia parcial del lóbulo medio. Con uso de contraste endovenoso no se observan focos de necrosis pulmonar. No se observa derrame pleural. Linfonodos hiliares derechos, aumentados de tamaño. Pequeño foco de relleno alveolar y atenuación en vidrio esmerilado en segmento posterior del lóbulo superior derecho. Corazón y grandes vasos normales. Leve cantidad de líquido pericárdico. Engrosamiento neoplásico de la pared del esófago conocido previamente. No se observan colecciones ni gas libre en el mediastino.
IMPRESIÓN: Hallazgos compatibles con neumonia basal derecha. Adenopatías hiliares derechas de aspecto reactivo. Engrosamiento neoplásico del esófago.